Antecedentes clínicos:
Carcinoide típico pulmonar. Se compara con exámenes previos, último de abril de 2018.

Descripción de hallazgos:
Vía aérea principal permeable. Signos de lobectomía superior izquierda. No se observa focos de condensación. Foco de vidrio esmerilado periférico en el segmento basal posterior del lóbulo inferior derecho, asociado algunas bronquiolectasias por tracción, de significativo mayor tamaño que en examen previo, aproximadamente mide 32 mm (previo de 23 mm). Otro foco periférico de vidrio esmerilado en el lóbulo medio ha disminuido de densidad. No se observa derrame pleural. Grandes vasos mediastínicos de calibre conservado. Corazón de tamaño normal, sin derrame pericárdico. No se observa adenopatías. Esqueleto torácico sin lesiones infiltrativas.

Impresión:
Focos de vidrio esmerilado pulmonares derechos, inespecíficos.